Descripción de hallazgos: Tráquea y bronquios principales permeables, con algunas secreciones mucosas adosadas en el bronquio intermediario y asociado a engrosamiento de la pared bronquial difusa. Se observa una importante reducción de la masa del lóbulo superior izquierdo, actualmente se ve representada por una banda de condensación a nivel de LSI, se ha repermeabilizado el bronquio lobar superior izquierdo, aunque su luz se observa irregular. No se visualiza engrosamiento pleural ni del pericardio a ese nivel, como tampoco los signos de infiltración hacia los bronquios para el lóbulo inferior izquierdo. Disminución importante del derrame pleural izquierdo, actualmente persiste derrame de leve cuantía, con realce lineal de la pleura y una imagen de loculación. Atelectasia pasiva parcial del lóbulo inferior izquierdo. Disminución importante de las adenopatías mediastínicas, cervicales, hiliares, y paracardíacas, a modo de ejemplo un adenopatía paratraqueal inferior de 20 mm actualmente mide 6 mm (imagen 147). Derrame pleural laminar a derecha, no evidente en estudio previo. Atelectasias subsegmentarias basales derechas. Corazón de tamaño normal. Marcapaso bicameral sin cambios. Ateromatosis coronaria y aórtica marginal. Cambios degenerativos de la columna vertebral dorsal, sin lesiones infiltrativas evidentes. En las fases contrastadas, se observa trombos intraluminales para las ramas del segmento basal del lóbulo inferior derecho, y del segmento lateral del lóbulo medio compatibles con tromboembolismo.
Impresión: Hallazgos compatibles con tromboembolismo pulmonar segmentario derecho. Disminución importante del tamaño y la extensión de la masa del lóbulo superior izquierdo, asociado a reducción de las adenopatías mediastínicas, hiliares y cervicales. Derrame pleural izquierdo encapsulado. Ateromatosis aorto-coronaria.